ANTECEDENTES:
Disnea.

DESCRIPCIÓN DE HALLAZGOS:
Tráquea y bronquios principales permeables. Moderado derrame pleural bilateral. Opacidades en vidrio esmerilado bilaterales difusas simétricas asociado a engrosamiento de septos interlobares. Corazón levemente aumentado de tamaño. Ateromatosis de aorta torácica. Arteria pulmonar aumentada de calibre a nivel del tronco mide 35 mm de diámetro. Permeable a nivel del tronco, ramas principales y segmentarias adecuadamente contrastadas.

IMPRESIÓN:
Signos de congestión pulmonar, cardiomegalia, derrame pleural. Aumento de calibre de la arteria pulmonar que puede traducir hipertensión pulmonar.